Informe de TC de tórax
Hallazgos: Examen técnicamente adecuado, con buena opacificación de la arteria pulmonar y sus ramas. No se observan defectos de llene en el árbol arterial pulmonar compatibles con trombos. Tronco de la arteria pulmonar de 26 mm de diámetro. Cámaras cardiacas de tamaño conservado, con relación VD/VI menor a 1. Aorta torácica de calibre normal, sin signos de disección. Presenta algunas placas ateromatosas hipodensas en aorta descendente y una pequeña calcificación parietal en el arco. No se observan linfonodos mediastínicos mayores de 10 mm. Superficies pleurales y pericardio sin alteraciones. Árbol traqueo-bronquial principal permeable. No se observa focos de condensación ni nódulos pulmonares sospechosos. Nódulo de 3 mm segmento lateral del lóbulo inferior derecho (imagen 176), parcialmente calcificado, posiblemente benigno. Banda atelectásica en lóbulo superior derecho con una pequeña bronquiectasia y otra fina banda en la língula. Algunas tenues densidades reticulares subpleurales en língula, posiblemente en contexto de cambios post actínicos. Esqueleto torácico sin lesiones destructivas. Cambios degenerativos dorsales. Clips en región mamaria izquierda y algunas calcificaciones mamarias bilaterales.
Impresión: Examen sin evidencias de tromboembolismo pulmonar. Ateromatosis aórtica. Tenues opacidades de aspecto atelectásico y cambios post actínicos incipientes en lóbulo superior izquierdo y língula.